TC de tórax

Hallazgos:
Nódulo pulmonar espiculado del lóbulo inferior izquierdo de aproximadamente 11 mm (imagen 83) sin variaciones significativas. La opacidad nodular del lóbulo inferior derecho ha disminuido significativamente de densidad, actualmente representada por un área tenue en vidrio esmerilado (imagen 90). Derrame pleural de leve cuantía bilateral. Angulación severa de la aorta torácica. Trombo mural de superficie regular en la aorta descendente torácica y aorta abdominal. Catéter venoso de hemodiálisis por femoral derecho con extremo distal en la unión cavo atrial. Hernia inguinal izquierda no complicada. Incidentalmente se aprecia signos de oclusión de la vena cava superior, con abundante colaterales mediastínicas y la pared torácica que renal principalmente hacia la vena ácigos. Arterias coronarias de origen convencional, dominancia derecha. Escasas placas de ateroma en segmento medio de la DA, no obstructivas.

Impresión:
Esclerosis cálcica avanzada de la válvula aórtica. Ateromatosis severa, tortuosidad y trombo mural en la aorta toracoabdominal, accesos vasculares iliofemorales de amplitud suficiente. Atrofia renal bilateral, oclusión de arteria renales. Nódulo pulmonar de lóbulo inferior izquierdo de aspecto sospechoso de malignidad, resolución del nódulo en lóbulo inferior derecho, moderado enfisema pulmonar. Ateromatosis coronaria no obstructiva. CAD-RADS 1